Informe de TC de tórax

Hallazgos:
Árbol tráqueo-bronquial principal permeable. Engrosamiento de las paredes bronquiales hacia los lóbulos inferiores. No se observa focos de condensación, ni nódulos sospechosos. Bandas atelectásicas bibasales. Leve enfisema paraseptal. No se observa derrame pleural. No se observa derrame pericárdico. Corazón de tamaño normal. Ateromatosis cálcica de arterias coronarias. Grandes vasos mediastínicos de trayecto y calibre conservados. Ateromatosis cálcica de la raíz aórtica, arco aórtico, aorta descendente aórtica y vasos supraaórticos. No se observa linfonodos mediastínicos aumentados de tamaño. Esqueleto torácico sin lesiones traumáticas ni infiltrativas. Catéter venoso central yugular derecho con extremo distal en vena cava superior. Sonda enteral con extremo distal en estómago.

Impresión:
Atelectasias bibasales. Leve enfisema pulmonar. Ateromatosis cálcica aorto-coronaria y de vasos supraaórticos.